TC de tórax
Hallazgos: Artefacto de movimiento respiratorio, que degrada la calidad de imagen. Vía aérea central permeable. Extensos focos de relleno alveolar y en vidrio esmerilado bilaterales de distribución en parche y predominio peribroncovascular. Enfisema paraseptal bilateral. Bronquiolectasias por tracción periféricas de predominio basal. No se observa panalización. Derrame pleural bilateral leve, mayor a derecha. Grandes vasos mediastínicos de calibre conservado. Calcificaciones parietales aórticas y en troncos supraaórticos. Corazón de tamaño normal. Calcificaciones coronarias y en plano valvular aórtico.No se observa derrame pericárdico. Linfonodos mediastínicos de hasta 15 mm en el eje menor en la región subcarinal. Sonda enteral avanzada a abdomen. Compromiso osteoblástico difuso costal bilateral y de vértebras dorsales, asociado secuelas de fracturas costales bilaterales.
Impresión: Hallazgos compatibles con neumonía multifocal. Leve derrame pleural bilateral. Enfisema y signos de fibrosis pulmonar. Linfonodos mediastínicos levemente aumentados de tamaño. Lesiones osteoblásticas en el esqueleto torácico sugerentes de implantes secundarios. Considerar primario prostático. Ateromatosis aortocoronaria.